TOMOGRAFÍA COMPUTADA DE TÓRAX
DESCRIPCIÓN DE HALLAZGOS: Artefacto de movimiento respiratorio hacia las bases pulmonares, que limita parcialmente la evaluación de las mismas. En este contexto se obtiene adecuada opacificación de la arteria pulmonar y sus ramas principales, no identificando defectos de llene sugerentes de tromboembolismo pulmonar. Corazón de tamaño normal, con relación VD / VI menor de 1. Tronco de la arteria pulmonar 28 mm. Aorta torácica de calibre y trayecto normal. Troncos supraaórticos elongados. Pericardio fino. No se observa derrame pleural significativo. Vía aérea central principal permeable. Extensos focos de condensación y opacidades en vidrio esmerilado de distribución periférica y peribroncovascular en lóbulos superiores asociadas a engrosamiento de los septos. En lóbulos inferiores las imágenes de condensación muestran cierto predominio peribroncovascular, con algunas áreas de respeto de la periferia. Linfonodos mediastínicos menores de 10 mm. Esqueleto torácico sin lesiones agresivas evidentes. Pequeña hernia hiatal por deslizamiento.
IMPRESIÓN DIAGNÓSTICA: Estudio sin signos categóricos de tromboembolismo pulmonar. Extenso compromiso pulmonar multifocal altamente sugerente de neumonía covid 19.